Informe de TC de tórax

Hallazgos:
Tráquea y bronquios principales permeables, con algunas secreciones. Leve engrosamiento bronquial. Tubo endotraqueal a 35 mm de la carina. Resolución casi completa de las opacidades en vidrio esmerilado de lóbulos superiores. No se observa focos de condensación pulmonar. Atelectasias subsegmentarias en lóbulos superiores, sin variaciones significativas. Moderado derrame pleural bilateral, mayor a derecha, de similar cuantía que último estudio, con densidad de agua, no presenta signos de loculación. Atelectasia parcial del lóbulo inferior derecho y completa del lóbulo inferior izquierdo, sin cambios. No se identifica defectos de llene del árbol arterial pulmonar central, sugerentes de trombos. Tronco de la arteria pulmonar de calibre normal. Corazón y vasos del mediastino sin cambios. Significativo aumento de grosor y de extensión del hematoma de la pared esofágica (máximo de 20 mm medido en la pared lateral derecha infracarinal, versus 10 mm en examen previo), actualmente sobrepasa la unión gastroesofágica, alcanzando la porción proximal de la curvatura menor del estómago. Se observa una imagen espontáneamente hiperdensa de aproximadamente 11 mm en su pared posterolateral izquierda, a la altura de la vena pulmonar inferior izquierda, con tenue extravasación del medio contraste en fase arterial y que persiste en la fase venosa (imágenes 192 serie 1 y 194 serie 3). Pequeñas burbujas de gas periféricas en la pared esofágica en tercios proximal y medio, que han aumentado respecto examen previo. No se observa neumomediastino ni colecciones mediastínicas. No se identifican linfonodos mediastínicos ni hiliares mayores de 10 mm. Se instalado un catéter venoso subclavio derecho, con extremo distal en vena cava superior. Resto sin variaciones significativas.

Impresión:
Significativo aumento de tamaño y extensión del hematoma intramural esofágico, con signos de sangrado en el tercio distal. Pequeñas burbujas de gas intramurales en aumento en esófago proximal y medio, sugerentes de neumatosis o perforación contenida. Moderado derrame pleural bilateral, de similar cuantía. Parcial resolución de las opacidades en vidrio esmerilado en los lóbulos superiores. Resto sin variaciones de relevancia que consignar.